TC DE TÓRAX
HALLAZGOS: Vía aérea principal permeable, con leve y difuso engrosamiento de las paredes bronquiales. No se observa focos de condensación. Leve enfisema pulmonar paraseptal, sin cambios. Persiste la imagen nodular cavitada subpleural del segmento basal lateral del lóbulo inferior derecho (imagen 223). En este control mide 6 mm, y no presenta cambios significativos en comparación con el estudio previo. Pequeño nódulo de 2 mm en el segmento anterior del lóbulo superior izquierdo (imagen 145) sin cambios. Grandes vasos mediastínicos permeables. Placas ateromatosas calcificadas en aorta. Corazón de tamaño normal. Calcificaciones coronarias y en el plano valvular aórtico. No se observa derrame pericárdico. Se observan adenopatías mediastínicas. Esqueleto torácico sin evidencia de lesiones traumáticas ni destructivas. Nódulo hipodenso renal izquierdo de aspecto quístico.
IMPRESIÓN: Pequeña imagen nodular cavitada del lóbulo inferior derecho, sin cambios. Leve enfisema pulmonar. Ateromatosis aortocoronaria.